Informe de TC de tórax

Descripción de hallazgos:
Se obtiene contraste adecuado de la arteria pulmonar. El tronco de la arteria pulmonar se observa de calibre normal. Imagen de trombo en arteria interlobar izquierda, extendiendose hacia la rama lingular. Adenopatía hiliar izquierda de 13 mm de diámetro. Camaras cardiacas de tamaño normal. Relacion VD/VI menor a 1. Foco de condensación en el segmento lingular inferior, compatible con una zona de infarto o hemorragia secundaria al tromboembolismo pulmonar. Foco de condensación en segmentos basales del LII, posiblemente atelectasia pasiva. Bandas atelectasicas en el lobulo inferior derecho. Derrame pleural laminar a izquierda. Arbol traqueobronquial principal permeable. Pequeño traqueocele posterior izquierdo.